Informe de TC de tórax
Descripción de hallazgos: Examen técnicamente adecuado, con buena opacificación de la arteria pulmonar y sus ramas. No se observan defectos de llene en el árbol arterial pulmonar compatibles con trombos. Tronco de la arteria pulmonar de 31 mm de diámetro. Corazón levemente aumentado de tamaño, con relación VD/VI < 1. Pericardio sin alteraciones. Grandes vasos mediastínicos sin alteraciones. Placas calcificadas en raíz aórtica, aorta ascendente, cayado, aorta descendente y vasos supraaórticos. Linfonodos mediastínicos aumentados de tamaño en grupos paraaórticos, hiliar izquierdo, y paratraqueales derechos de hasta 11 mm Derrame pleural laminar derecho y leve a izquierda. Árbol traqueo-bronquial principal permeable. Focos parcheados de atenuación en vidrio esmerilado, en algunas zonas confluentes, peribroncovasculares, con cierto respecto periférico que comprometen ambos lóbulos con mayor confluencia hacia los lóbulos superiores. Discreto engrosamiento de los septos interlobulillares. Atelectasias subsegmentarias en la base izquierda. Algunas áreas de enfisema paraseptal y centrolobulillar apicales bilaterales. Marcapasos en la región torácica anterior izquierda, con electrodos continuos cuyos extremos distales se ubican en aurícula y ventrículo derechos. Ascitis en las porciones visibles del abdomen.
Impresión: Examen sin evidencias de tromboembolismo pulmonar. Extensos focos de atenuación en vidrio esmerilado. Considerar en el diagnóstico diferencial entre edema pulmonar, distress respiratorio y con menor probabilidad, hemorragia alveolar. Leve derrame pleural bilateral, mayor izquierda. Leve enfisema pulmonar de predominio paraseptal. Cardiomegalia. Dilatación de la arteria pulmonar. Ateromatosis aórtica y de vasos supraaórticos